Informe de TC de tórax
Hallazgos: Grandes vasos mediastínicos de calibre normal. Corazón de tamaño normal. No se observan adenopatías mediastínicas. Tráquea y bronquios principales permeables. No se observan focos de condensación, derrame pleural ni neumotórax. No se observa derrame pericárdico ni neumomediastino. Incidentalmente en los cortes abdominales se observa marcada esteatosis hepática difusa. En ventana ósea se observa un rasgo de fractura lineal del arco anterior de la décima costilla, no desplazada.
Impresión: Fractura no desplazada del arco anterior de la décima costilla izquierda. Esteatosis hepática difusa.